Informe de TC de tórax

Antecedentes:
Obs síndrome paraneoplásico, anafilaxis recurrente.

Hallazgos:
Vía aérea principal permeable, con secreciones en el lumen de la tráquea y bronquio fuente derecho. No se observa focos de condensación ni nódulos pulmonares sospechosos. Bandas atelectásicas basales izquierdas. No se observa derrame pleural. Superficie pleural lisa. El tronco arteria pulmonar mide 32 mm. Restantes vasos del mediastino de calibre normal. Corazón de tamaño normal. Calcificaciones en arterias coronarias. No se observa derrame pericárdico. Linfonodos mediastínicos de tamaño normal. Esqueleto torácico sin lesiones destructivas. Cálculo calcificado en el lumen vesicular y calcificación de 4 mm en el seno renal derecho. Disminución difusa de la densidad hepática. Pequeña solución de continuidad con una burbuja de gas en el plano cutáneo de la pared torácica anterior paraesternal izquierda de 13 mm.

Impresión:
Leve dilatación del tronco de la arteria pulmonar. Ateromatosis coronaria. Esteatosis hepática difusa. Colelitiasis. Nefrolitiasis derecha no obstructiva.